Informe de TC de tórax
Antecedentes clínicos: Dolor torácico.
Descripción de hallazgos: Vía aérea permeable y calibre conservado. Parénquima sin focos de condensación o nódulos mayores de 5 mm. Banda atelectásicas subsegmentarias basales bilaterales. Pleura normal. Aorta de trayecto y calibre conservado. Corazón normal. Linfonodos mediastínicos e hiliares de tamaño normal. Esófago de grosor conservado. Hernia diafragmática posterior bilateral con contenido adiposo. Nódulo tiroideo derecho de 16 mm. Fractura de la sexta costilla derecha con mínimo desplazamiento y signos de consolidación en evolución. No se identifican lesiones óseas expansivas o destructivas. Partes blandas de la pared torácica normal.
Impresión: Fractura costal derecha. Nódulo tiroideo derecho.